TOMOGRAFÍA COMPUTADA DE TÓRAX

HALLAZGOS:
Artefacto de movimiento respiratorio. Vía aérea principal permeable. No se observa focos de condensación. No se observa derrame pleural. Superficies pleurales lisas. Grandes vasos mediastínicos de trayecto y calibre conservados. Corazón de tamaño normal. Leve cantidad de líquido pericárdico. Masa sólida en mediastino anterior, lateralizada a izquierda, de límites poco definidos, que mide aproximadamente 32 x 16 mm, se asocia a erosión de la cortical posterior del esternón y se encuentra en estrecho contacto con la vena innominada. Algunos linfonodos prevasculares y supraclaviculares izquierdos de hasta 16 mm. Signos de mastectomía izquierda. Severa hepatomegalia con numerosas lesiones focales hepáticas y extensa ascitis, compatible con diagnóstico de referencia.

IMPRESIÓN:
Masa sólida mediastínica anterior de aspecto neoplásico con compromiso esternal. Linfonodos supraclaviculares izquierdos y prevasculares levemente aumentados de tamaño.